Hallazgos:
Contraste adecuado de la arteria pulmonar. Defecto de llenado lineal adherido a la pared en rama para el lóbulo inferior derecho, compatible con trombo, que se insinúa nacimiento de las ramas segmentarias, que estaba presente en examen previo y ha disminuido de extensión. Otras finas imágenes lineales en la rama para el segmento basal lateral del lóbulo inferior izquierdo, también compatibles con trombo. Tronco de la arteria pulmonar de calibre normal. Corazón de tamaño conservado. No se observa derrame pericárdico. Tiroides aumentada de tamaño en forma difusa. Aorta torácica de calibre normal. Imagen hipodensa de aproximadamente 12 mm que protruye al lumen de la vena cava superior, parcialmente oclusiva, previo a su desembocadura en la aurícula derecha. Derrame pleural bilateral leve, mayor a derecha. No se observaron adenopatías. Hernia hiatal por deslizamiento, con leve cantidad de líquido adyacente. Vía aérea principal permeable. Engrosamiento difuso de las paredes bronquiales. Menor calibre de los vasos en el parénquima del lóbulo inferior derecho. Focos de vidrio esmerilado extensos peribroncovasculares y periféricos bilaterales, mayores en lóbulos superiores y lóbulo inferior izquierdo, en los lóbulos inferiores presentan morfología en halo reverso. No se observa condensaciones. Ascenso de la cúpula frénica izquierda. No se observan lesiones óseas de carácter agresivo.

Impresión:
Tromboembolismo pulmonar bilateral lobar inferior derecho y segmentario bibasal de aspecto crónico. No se observan signos categóricos de tromboembolismo pulmonar agudo. Trombosis parcial de vena cava superior. Neumonía multifocal, con características altamente sugerentes de neumonía por Covid 19. Leve derrame pleural bilateral. Bocio difuso. Pequeña hernia hiatal.